TC de tórax
Descripción de hallazgos: Árbol traqueo-bronquial principal permeable. No se observa imágenes de condensación ni nódulos sospechosos. Tenue engrosamiento del intersticio interlobulillar bilateral, posiblemente congestivo. Derrame pleural bilateral, leve a derecha y mínimo a izquierda. Aumento de tamaño de las cavidades cardiacas izquierdas y leve aumento de grosor de las paredes del VI. Pericardio sin alteraciones. Extensas calcificación de las arterias coronarias. Catéter venoso central derecho, con extremo distal en aurícula derecha. En la vena braquiocefálica derecha, a la altura del borde superior del arco aórtico, se observa disminución de calibre del vaso hasta alcanzar sólo el tamaño del diámetro del catéter tunelizado, en un segmento de 12 mm de largo. Las venas yugular y subclavia derechas, así como las venas principales izquierdas se encuentran permeables. Presencia de algunas colaterales venosas en la región pectoral derecha. Arteria pulmonar de calibre conservado, mide 29 mm. Aorta ascendente, cayado aórtico y vasos supraaórticos de calibre y trayecto conservado, con múltiples placas ateromatosas calcificadas sin estenosis significativa. En la aorta descendente torácica distal, se identifica flap de disección en un segmento de 75 mm de extensión y diámetro máximo en la zona de disección de 40 mm. Las arterias intercostales adyacentes a la disección nacen del lumen verdadero. No se observa linfonodos mediastínicos mayores de 10 mm de diámetro menor. Aumento difuso de la densidad del esqueleto torácico, posiblemente en contexto de nefropatía. Glándula tiroides heterogénea, con algunos nódulos hipodensos, el mayor a izquierda de 10 mm.
Impresión: Disección de la aorta descendente. Estenosis de vena braquiocefálica derecha. Dilatación de cavidades cardiacas izquierdas e hipertrofia ventricular izquierda. Derrame pleural bilateral. Ateromatosis aorto-coronaria y de vasos supraaórticos.